INFORME DE TC DE TÓRAX

HALLAZGOS:
Árbol traqueo-bronquial principal permeable. No se observa imágenes de condensación ni nódulos pulmonares sospechosos. Bullas apicales derechas de hasta 16 mm. Neumotórax izquierdo leve-moderado, sin desplazamiento del mediastino. No se observa derrame pleural. Pericardio sin alteraciones. Corazón de tamaño normal. Grandes vasos mediastínicos de trayecto y calibre habituales. No se observa linfonodos mediastínicos aumentados de tamaño. Esqueleto torácico sin lesiones traumáticas ni infiltrativas evidentes.

IMPRESIÓN:
Neumotórax izquierdo leve-moderado. Bullas apicales a derecha. Se avisa a paciente de su diagnostico, se sugiere consultar en urgencias.